TC DE TÓRAX

HALLAZGOS:
Corazón aumentado de tamaño. Marcapasos con electrodos en aurícula y ventrículo derechos. Aorta torácica de calibre normal con ateroma calcificado del arco y segmento descendente. Tronco de arteria pulmonar de calibre normal. Múltiples linfonodos mediastínicos levemente aumentado de tamaño, el mayor corresponde a ganglios subcarinal parcialmente calcificado, de 17 mm. Tráquea y grandes bronquios permeables. Leve engrosamiento difuso de las paredes bronquiales. Pulmones adecuadamente insuflados, alteración pulmonar difusa caracterizada por opacidad reticular fina intra lobulillar de distribución preferente periférica, sin panal ni bronquiectasias. Mínimo enfisema pulmonar caracterizado por algunas bulas aisladas. No observo foco de condensación, masas, o nódulos pulmonares sospechosos. Banda parenquimatosa atelectásica en el lóbulo superior derecho.

IMPRESIÓN:
Cardiomegalia. Ateromatosis cálcica de aorta torácica. Adenopatía sub carinal parcialmente calcificada, inespecífica. Enfermedad pulmonar difusa asociada a leve enfisema, sin patrón característico de UIP.